DESCRIPCIÓN DE HALLAZGOS: Árbol traqueo-bronquial principal permeable. No se observa focos de condensación ni nódulos pulmonares. Enfisema paraseptal sustancial en lóbulos superiores. No se observa derrame pleural ni neumotórax. Corazón de tamaño normal. Placas calcificadas en arterias coronarias. Grandes vasos mediastínicos de calibre normal. Finas placas de ateromas calcificados en la aorta y arteria subclavia izquierda. No se observa linfonodos mediastínicos aumentado de tamaño. Esqueleto torácico sin lesiones de aspecto agresivo. Secuela de fractura de octavo y noveno arcos costales anteriores derechas. Ginecomastia bilateral. Cirrosis hepática, esplenomegalia, ascitis severa y várices periesofágicas.
IMPRESIÓN: Examen sin hallazgos sugerentes de diseminación en el tórax de primario conocido. Enfisema pulmonar. Ateromatosis cálcica aorto-coronaria y de la arteria subclavia izquierda.